Descripción de hallazgos: Árbol tráqueo bronquial principal permeable. No se observa focos de condensación ni nódulos sospechosos. Superficies pleurales y pericardio sin alteraciones. Corazón de tamaño normal, con adecuada relación entre sus cámaras. Grandes vasos mediastínicos permeables y de calibre normal. No se identifica linfonodos aumentados de tamaño. Esqueleto torácico sin lesiones traumáticas ni destructivas.
Impresión: Examen sin hallazgos de significado patológico.